TC de tórax

Hallazgos:
Tráquea y bronquios principales permeables. El foco de atenuación en vidrio esmerilado del LID ha evolucionado a condensación con broncograma aéreo, lo que hace menos probable el diagnóstico de Sarcoidosis. Esta imagen también es atípica para infección por P. jiroveci. Persiste el engrosamiento de septos interlobulillares de aspecto nodular, Nódulo poligonal de 6mm en LSD con aspecto de linfonodo intraparenquimatoso, sin cambios con respecto a estudio previo. Pequeñas bandas atelectásicas bibasales. Banda atelectásica de aspecto cicatricial en segmento posterior del LSD. No se observa derrame pleural. Corazón de tamaño normal. Leve derrame pericárdico. Persisten adenopatías mediastínicas e hiliares bilaterales, sin cambios significativos. Grandes vasos mediastínicos de calibre y trayecto normales. Esqueleto torácico sin lesiones infiltrativas.

Impresión:
Foco de consolidación pulmonar en LID. Adenopatías mediastínicas e hiliares bilaterales, sin cambios. Leve derrame pericárdico.